Descripción de hallazgos:
Examen técnicamente adecuado, con buena opacificación de la arteria pulmonar y sus ramas. No se observan defectos de llene en el árbol arterial pulmonar compatibles con trombos. Tronco de la arteria pulmonar de 31 mm de diámetro. Cámaras cardiacas de tamaño conservado, con relación VD/VI menor a 1. No se observa derrame pericárdico. Calcificación de vasos coronarios. Stent en arteria DA. Dilatación aneurismática de la aorta descendente, mide 40 mm. Extensa ateromatosis de la aorta torácica y abdominal destacando múltiples placas de ateroma ulceradas, inestables. Ateromatosis de vasos supraaorticos, Linfonodos subcarinales calcificados. No se observan linfonodos mediastínicos aumentados de tamaño. No se observa derrame pleural. Árbol traqueo-bronquial principal permeable. Bronquiectasias y bronquiolectasias periféricas de predominio en segmentos apicales de lóbulos superiores y en menor medida en segmentos basales y posteriores de lóbulos inferiores. Se asocia a opacidades reticulares y disminución del volumen pulmonar. Áreas de relleno alveolar en el segmento apical del lóbulo superior derecho y segmento apicoposterior del lóbulo superior izquierdo. Leve progresión del vidrio esmerilado y focos de condensación en segmentos basales de lóbulos inferiores. Resto del estudio sin cambios.

Impresión:
Examen sin evidencias de tromboembolismo pulmonar. Signos de enfermedad pulmonar intersticial difusa fibrosante, con patrón indeterminado UIP, con leve progresión de las áreas de relleno alveolar. Dilatación del tronco de la arteria pulmonar. Extensa ateromatosis aórtica, con múltiples placas ulceradas, inestables. Dilatación aneurismática de la aorta descendente. Resto sin cambios.